Tomografía computada de tórax
Hallazgos: Árbol traqueobronquial principal permeable. Numerosas opacidades en vidrio esmerilado de distribución predominantemente peribroncovascular que comprometen todos los lóbulos pulmonares, la mayoría de ellas de morfología redondeada. Dos de ellas, en el lóbulo medio y en el segmento anterior del lóbulo superior izquierdo conforman el signo del halo. No se identifica derrame pleural. Grandes vasos mediastínicos de trayecto y de calibre normal. Corazón de tamaño normal, no se observa derrame pericárdico. Linfonodos mediastínicos de tamaño normal. No se observa lesiones óseas de aspecto agresivo. Esteatosis hepática difusa.
Impresión: Hallazgos compatibles con neumonía Covid 19 (patrón típico). Esteatosis hepática.